Informe de TC de tórax

Descripción de hallazgos:
Árbol traqueo-bronquial principal permeable. No se observa focos de condensación. En el pulmón derecho prácticamente han desaparecido las opacidades en vidrio esmerilado del lóbulo superior. Los nódulos pulmonares del LSD descritos en estudios previos miden actualmente 4 mm (imagen 87) y 5 mm (imagen 141), no presentan cambios significativos respecto a estudio previo. En el pulmón izquierdo en el segmento ápico-posterior del LS persisten los nódulos anteriormente descritos, de 7 mm (imagen 55), 7 y 8 mm (imagen 62), sin variación significativa. El nódulo lingular inferior ha aumentado de tamaño, mide 5 mm (imagen 223) y anteriormente medía 3 mm. Las opacidades reticulares asociadas a bronquiectasias por tracción de los lóbulos inferiores, mayores a derecha, no presentan variaciones. No se observa derrame pleural ni neumotórax. Corazón de tamaño normal. Leve dilatación de la aorta ascendente hasta 40 mm, sin cambios. Resto de los vasos mediastínicos de trayecto y calibre normal. No se observa linfonodos mediastínicos ni hiliares aumentados de tamaño. No han aparecido lesiones óseas destructivas.

Impresión diagnóstica:
Nódulos pulmonares bilaterales, uno lingular que ha aumentado de tamaño, mientras el resto permanece estable. Desaparición las opacidades en vidrio esmerilado del lóbulo superior derecho. Leve dilatación de aorta ascendente, sin cambios.